Informe de TC de tórax
Descripción de hallazgos: Tráquea y bronquios principales de calibre conservado y permeables. Arco aórtico, tronco de arteria pulmonar y vasos supraaórticos de calibre y trayecto conservado, permeables. Cavidades cardiacas sin alteraciones. No se observa derrame pericárdico. Parénquima pulmonar de adecuada transparencia. Fenómenos hipoventilatorios bibasales. Nodulo de 3 mm en el segmento apicoposterior del LSI. Nodulo de 7 mm en el segmento basal posterior del LII. Nodulo de 4 mm en el segmento basal posterior del LID. No se observa derrame pleural ni neumotórax. Leve engrosamiento parietal difuso del tercio medio y distal del esófago, con contenido líquido en el lumen.
Impresión: Leve engrosamiento parietal difuso del tercio medio inferior del esófago. Nodulos pulmonares de naturaleza indeterminada.